Tomografía computada de tórax
Hallazgos: Árbol traqueo-bronquial principal permeable. No se observa imágenes de condensación ni nódulos mayores de 5mm. Nódulo calcificado en el segmento posterior del lóbulo superior derecho de 3mm (imagen 97), sin cambios. No han aparecido nuevos nódulos. Superficies pleurales y pericardio sin alteraciones. Corazón de tamaño normal. Grandes vasos mediastínicos de trayecto y calibre normales. No se observa linfonodos mediastínicos aumentados de tamaño. No se observa lesiones óseas destructivas. Reservorio de quimioterapia en plano subcutáneo de la región pectoral derecha, con extremo distal del catéter en vena cava superior.
Impresión diagnóstica: Pequeño nódulo calcificado del LSD estable.